Hallazgos: Se identifican defectos de llene centrales endoluminales, en ramas de la arteria pulmonar para el lóbulo superior derecho, compatible con tromboembolismo. Examen con artefacto de movimiento lo que limita la calidad del estudio. Árbol traqueo bronquial principal permeable, con escasas secreciones en el bronquio fuente derecho. Imagen en vidrio esmerilado apicales izquierdas. Pequeñas bulas aisladas bilaterales, sin cambios. Atelectasias segmentarias basales derechas y atelectasia casi completa del lóbulo inferior izquierdo, de aspecto pasivo, segundaria a moderado derrame pleural ipsilateral, no evidente en TC previo. Pericardio sin alteraciones. Corazón de tamaño normal. Relación VD/VI <1 El tronco de arteria pulmonar mide 25 mm y la aorta ascendente mide 33 mm. Grandes vasos mediastínicos de trayecto y calibre conservado. Catéter venoso central yugular derecho, con su extremo distal a nivel de la vena cava superior. Persiste linfonodo hiliar derecho, de hasta 10 mm, sin cambios significativos. Esqueleto torácico sin lesiones traumáticas ni infiltrativas evidentes. Sonda enteral con su extremo distal en cuerpo gástrico.
Impresión: Compatible con tromboembolismo pulmonar agudo, en ramas segmentarias para el lóbulo superior derecho, sin signos de sobrecarga de cavidades derechas. Moderado derrame pleural izquierdo, con atelectasia pasiva casi completa del lóbulo inferior ipsilateral, no evidente en TC previo. Linfonodo hiliar derecho prominente, sin cambios, inespecífico.